DESCRIPCIÓN DE HALLAZGOS:
Árbol traqueo-bronquial principal permeable. Leve engrosamiento difuso de las paredes bronquiales. Enfisema pulmonar de predominio paraseptal mayor en las regiones medias y superiores. Aumento atenuación en vidrio esmerilado de predominio basal bilateral, asociado retículo periférico. En las regiones posteriores de los segmentos superiores se observan formaciones quísticas que es difícil precisar si corresponde a panal o enfisema. Nódulo de 8 mm en el lóbulo inferior derecho (imagen 165) y de 5 mm en el mismo lóbulo (imagen 176). En el lóbulo inferior izquierdo nódulo de 8 mm (imagen 192). Nódulo de 5 mm en lóbulo superior izquierdo (imagen 122). No se identifican imágenes de condensación. Superficies pleurales y pericardio sin alteraciones. Aorta torácica de trayecto y calibre conservado. Placas de ateroma complejas en la aorta descendente y región visible de aorta abdominal. Placas cálcicas en arterias coronarias. Estenosis menor de 50% en el origen de la subclavia izquierda. Tronco de arteria pulmonar de calibre conservado. Corazón de tamaño normal No se observan linfonodos mediastínicos aumentados de tamaño. Esqueleto torácico sin lesiones traumáticas ni infiltrativas evidentes.

IMPRESIÓN:
Nódulos pulmonares bilaterales inespecíficos. Enfisema pulmonar. Enfermedad pulmonar intersticial con mayor probabilidad en relación a tabaco. (RB-ILD o DIP). Ateromatosis aorto-coronaria.